TC de tórax

Hallazgos:
Vía aérea principal permeable. No se observa focos de condensación ni nódulos pulmonares mayores de 4 mm. No se observa derrame pleural, superficie pleural lisa. Grandes vasos mediastínicos y de calibre normal. Corazón de tamaño normal, sin derrame pericárdico. Linfonodos mediastínicos de tamaño normal. Esqueleto torácico sin lesiones traumáticas o infiltrativas.

Impresión:
Sin evidencias de diseminación secundaria.